TOMOGRAFÍA COMPUTADA DE TÓRAX

DESCRIPCIÓN DE HALLAZGOS:
Se logra adecuado contraste a nivel de arteria pulmonar y sus ramas segmentarias. No se identifican defectos de llene endoluminales compatibles con trombos. Arteria pulmonar de calibre normal, mide hasta 22 mm de diámetro máximo. Aorta toráxica, troncos arteriales supra aorticos y arteria pulmonar de calibre normales y permeables. Algunas placas aorticas parietales calcificadas. Corazón aumentado de tamaño a expensas principalmete de aurícula y ventrículo derechos, sin derrame pericardico. Lo anterior se asocia a reflujo del contraste a vena cava inferior. Árbol tráqueo-bronquial principal de calibre normal y permeable. Hacia la periferia pulmonar existe retículo intralobulillar, asociado a bronquíoloectasias por tracción y algunas zonas de enfisema centrolobulillar. No hay derrame pleural ni neumotórax. No se observa linfonodos mediastínicos mayores a 10 mm.

IMPRESIÓN:
Examen negativo para tromboembolismo pulmonar actual. Enfermedad pulmonar difusa con patrón de NSIP. Cardiomegalia. Ateromatosis calcica de aorta abdominal.